TC de tórax
Descripción de hallazgos: Árbol traqueobronquial principal permeable. No se observa focos de condensación ni nódulos de aspecto sospechoso. Superficies pleurales y pericardio sin alteraciones. Corazón de tamaño normal. Grandes vasos mediastínicos de trayecto y calibre conservado. Linfonodos mediastínicos de tamaño normal. No se observa lesiones de aspecto infiltrativo en esqueleto torácico.
Impresión: Examen sin hallazgos de significado patológico.